Hallazgos:
Árbol traqueo-bronquial principal permeable. No se observan imágenes de condensación ni nódulos mayores de 6 mm. Superficies pleurales y pericardio sin alteraciones. Corazón de tamaño normal. Grandes vasos mediastínicos de trayecto y calibre normales. No se observan linfonodos mediastínicos aumentados de tamaño. Fractura del tercio medio de la clavícula izquierda de rasgo longitudinal, con una distracción de 2 mm de aspecto agudo, en una clavícula con estigmas de fractura antigua.

Impresión diagnóstica:
Fractura del tercio medio de la clavícula izquierda.